Hallazgos:
Examen técnicamente adecuado, con buena opacificación de la arteria pulmonar y sus ramas. No se observan defectos de llene en el árbol arterial pulmonar compatibles con trombos. Tronco de la arteria pulmonar de 20 mm de diámetro. Relación VD/VI < 1. Ambos valores en rango normal. Grandes vasos mediastínicos sin alteraciones. No se observan linfonodos mediastínicos aumentados de tamaño. Corazón de tamaño normal. Superficies pleurales y pericardio sin alteraciones. Árbol traqueo-bronquial principal permeable. Atelectasias subsegmentarias en ambos lóbulos inferiores. No se observan imágenes de condensación. Esqueleto torácico sin lesiones de aspecto traumático ni sustitutivo. Esteatosis hepática como hallazgo incidental.

Impresión diagnóstica:
Examen sin evidencias de tromboembolismo pulmonar. Atelectasis subsegmentarias en ambos lóbulos inferiores.